TC DE TÓRAX
HALLAZGOS: Árbol traqueobronquial principal permeable, con secreciones en el lumen de la tráquea. Se mantiene sin cambios significativos el enfisema paraseptal sustancial y centrolobulillar confluente bilateral, además del vidrio esmerilado periférico basal asociado a bronquielectasias por tracción. No se identifican foco de condensación ni nódulos pulmonares. No se observa derrame pleural ni neumotórax. Corazón de tamaño normal, con algunas calcificaciones coronarias. No se observa derrame pericárdico. Grandes vasos mediastínicos de calibre normal. Ateromatosis aórtica de troncos supraaórticos, predominantemente no calcificada. El tronco de la arteria pulmonar mide 23 mm. Adenopatía paraesofágica derecha de 12 mm (previo 8 mm) y cervicales inferiores izquierdas de 13 mm (estables). Linfonodos mediastínicos e hiliares derechos calcificados. No se observan lesiones óseas de aspecto agresivo. Reservorio de quimioterapia infraclavicular derecho, con extremo distal de catéter en vena cava superior.
IMPRESIÓN: Enfisema asociado a fibrosis pulmonar, sin cambios significativos. Adenopatía paraesofágica derecha de mayor tamaño. Adenopatías cervicales inferiores izquierdas estables. Ateromatosis aortocoronaria.